TC de tórax
Hallazgos: Examen limitado por artefacto de movimiento respiratorio y adquisición en espiración. Vía aérea principal permeable, con calcificación de las paredes de la vía aérea central. Bronquiectasias cilíndricas y varicosas en el lóbulo superior derecho, que se encuentra disminuido de volumen. Pequeños nódulos calcificados en el lóbulo medio, benignos. No se observa focos de condensación ni nódulos de carácter sospechoso. Bandas atelectásicas bibasales. Aumento difuso de tamaño de la glándula tiroides. Grandes vasos mediastínicos de calibre conservado, extensas calcificaciones parietales aórticas así como en troncos supraaórticos. Corazón de tamaño normal, no se observa derrame pericárdico. Extensas calcificaciones en arterias coronarias. Pequeña hernia hiatal por deslizamiento. Líquido pleural laminar izquierdo. No se identificaron adenopatías. Sin lesiones óseas de carácter agresivo. Acuñamiento del cuerpo vertebral L1. Nódulo hipodenso exofítico en el polo superior del riñón izquierdo, que puede corresponder a quiste.
Impresión: Sin evidencias de neumonía. Bronquiectasias y atelectasia parcial del lóbulo superior derecho. Extensa ateromatosis aortocoronaria. Pequeña hernia hiatal. Acuñamiento de L1. Bocio difuso.